INFORME DE TC DE TÓRAX

DESCRIPCIÓN DE HALLAZGOS:
Árbol traqueo-bronquial principal permeable. No hay imágenes de condensación. Opacidades lineales y mínima dilatación bronquiolar de aspecto residual en base pulmonar izquierda. Nódulo solido pulmonar de 5 mm en segmento posterior del lóbulo superior derecho, sin cambios (im 109). No se observa nuevos nódulos pulmonares. Engrosamiento pleuropulmonar irregular de lóbulos superiores. Dos bulas en ápex izquierdo. Imagen quística pulmonar de 9 mm en lóbulo medio. Superficie pericárdica sin alteraciones. Grandes vasos mediastínicos de calibre y trayecto normal. Mínimas calcificaciones parietales en aorta descendente. No se observa linfonodos mediastínicos ni axilares aumentados de tamaño. Cambios quirúrgicos de reconstrucción mamaria izquierda. Secuelas de fracturas de sexto y séptimo arcos costales derechos. Hernia diafragmática posterior derecha con contenido adiposo.

IMPRESIÓN:
Pequeño nódulo pulmonar en LSD, sin cambios con respecto a estudio previo. Engrosamiento pleuropulmonar de lóbulos superiores, inespecífico, pudiera corresponder a cambios post actínicos o ser una manifestación de fibroelastosis pleuropulmonar.